Hallazgos: Examen técnicamente adecuado, con buena opacificación de la arteria pulmonar y sus ramas. No se observan defectos de llene en el árbol arterial pulmonar compatibles con trombos. Tronco de la arteria pulmonar de 28 mm de diámetro. Cámaras cardiacas de tamaño conservado, con relación VD/VI < 1. Leve derrame pericárdico. Grandes vasos mediastínicos sin alteraciones. No se observan linfonodos mediastínicos aumentados de tamaño. Superficies pleurales lisas. Árbol traqueo-bronquial principal permeable. Múltiples quistes aéreos bilaterales de pared fina, centrales y subpleurales, de predominio bibasal, el mayor de ellos de 28 mm en el segmento basal posterior del LID. El parénquima pulmonar interpuesto entre los quistes es normal. No se observan focos de condensación. Esqueleto torácico sin lesiones traumáticas ni infiltrativas evidentes.
Impresión diagnóstica: Examen sin hallazgos sugerentes de tromboembolismo pulmonar. Compatible con enfermedad pulmonar quística.